Tomografía computada de tórax

Hallazgos:
Vía aérea principal permeable. No se observa focos de condensación ni nódulos pulmonares. Han disminuido de tamaño los nódulos cisurales izquierdos, con aspecto de linfonodos intrapulmonares. No se identifica derrame pleural. Superficie pleural lisa. Grandes vasos mediastínicos permeables y de calibre normal. Corazón de tamaño normal, no se observa derrame pericárdico. En este control no se observa adenopatías mediastínicas, hiliares ni axilares. Esqueleto torácico sin lesiones destructivas.

Impresión:
Sin hallazgos patológicos.